TOMOGRAFÍA COMPUTADA DE TÓRAX
HALLAZGOS: Árbol tráqueo-bronquial principal permeable. No se observa imágenes de condensación. Nódulo subpleural de 7 mm en el segmento posterior del lóbulo superior derecho (imagen 111), sin cambios. Nódulo calcificado de 5 mm en el segmento basal posterior del lóbulo inferior derecho, benigno. No se observa otros nódulos. Persiste pequeña área de retículo intralobulillar en el segmento lateral del lóbulo medio, inespecífica, sin cambios. Engrosamiento pleural focal calcificado en el lóbulo superior derecho, sin variaciones. No se observa derrame pleural. Grandes vasos mediastínicos de calibre y trayecto normales. Corazón de tamaño normal. Pericardio sin alteraciones. No se observa linfonodos mediastínicos aumentados de tamaño. No se observa lesiones óseas traumáticas ni destructivas.
IMPRESIÓN: Nódulo pulmonar subpleural derecho, estable. Resto sin variaciones.